TC de tórax
Hallazgos: Árbol traqueo-bronquial principal permeable. Pulmones adecuadamente insuflados, sin imágenes de condensación. En el segmento posterior del lóbulo inferior derecho se observan 2 nódulos sólidos, uno con calcificación central benigna de 6 mm (263) y adyacente otro no calcificado (263) de 5mm. En el segmento superior del lóbulo inferior derecho se observa otro nódulo sólido de 7 mm (imagen 200) Contornos pleurales y pericardio sin alteraciones. Corazón de tamaño normal. Grandes vasos mediastínicos de trayecto calibre conservado. No se observan adenopatías mediastínicas. Esófago dilatado con contenido líquido en su interior asociado a ascenso de la unión gastro-esofágica hacia el tórax. Cambios degenerativos de la columna tóraco-lumbar. No se observan lesiones traumáticas ni infiltrativas evidentes en esqueleto torácico.
Impresión: Nódulo pulmonar derecho de naturaleza indeterminada.